Informe de TC de tórax

Hallazgos:
Vía aérea principal permeable. No se observa focos de condensación. Imágenes aisladas de enfisema centrolobulillar. Pequeño nódulo de 4 mm en el segmento lateral del lóbulo medio (imagen 165). No se observa derrame pleural. Superficie pleural lisa. Grandes vasos del mediastino permeables y de calibre conservado. Corazón de tamaño normal, no se observa derrame pericárdico. Calcificaciones en el trayecto de las arterias coronarias. Linfonodos mediastínicos de tamaño normal. Acuñamiento del cuerpo vertebral L1. Secuelas de fracturas costales anteriores derechas.

Impresión:
Pequeño nódulo pulmonar del lóbulo medio, de naturaleza indeterminada. Ateromatosis coronaria. Acuñamiento vertebral lumbar.